Informe de TC de tórax
Hallazgos: Vía aérea principal permeable, secreciones traqueales. No se observa focos de condensación. Moderado derrame pleural derecho, con densidad de agua y sin signos de loculación. Atelectasia parcial del lóbulo inferior derecho, del segmento basal posterior del lóbulo inferior izquierdo y atelectasia lingular inferior. No se observa nódulos pulmonares de carácter sospechoso. Catéter yugular derecho con extremo distal en vena braquiocefálica derecha. Dilatación de la arteria pulmonar, mide 38 mm. Calcificaciones parietales aórticas y en troncos supraaórticos. Corazón aumentado de tamaño en forma global. Leve derrame pericárdico, con bolsillo mayor de 9 mm. Calcificaciones coronarias. Prótesis valvular aórtica. Tiroides con algunos nódulos hipodensos. No se observa adenopatías mediastínicas. Linfonodos hiliares derechos de hasta 11 mm. Enfisema de partes blandas en pared torácica anterior, mayor a derecha. Alambres de esternotomía continuos y bien alineados, separación entre los segmentos óseos esternales de manubrio y tercio proximal y medio del cuerpo de hasta 6 mm. La separación en la apófisis cifoides es de 12 mm. No se observa neumomediastino. Nódulo suprarrenal izquierdo de 17 mm, con densidad de 1 UH.
Impresión: Moderado derrame pleural derecho. Signos de hipertensión pulmonar. Cardiomegalia. Leve derrame pericárdico. Nódulos tiroideos. Ateromatosis aortocoronaria de troncos supraaórticos. Diástasis de esternotomía. Adenoma suprarrenal izquierdo.